Informe de TC de tórax
Hallazgos: Vía aérea principal permeable. No se observa focos de condensación ni nódulos pulmonares mayores de 4 mm. No se observa derrame pleural. No grandes vasos mediastínicos permeables y de calibre conservado. Corazón de tamaño normal. Linfonodos mediastínicos de tamaño normal. No se observa adenopatías hiliares ni axilares. Linfonodo en cadena mamaria interna derecha de 5 mm (imagen 39, ventana mediastínica). Mama derecha heterogénea, con aumento de grosor del plano cutáneo, posiblemente en contexto de cambios post tratamiento. Esqueleto torácico sin lesiones infiltrativas.
Impresión: Pequeña adenopatía en cadena mamaria interna derecha.